Informe de TC de tórax

Hallazgos:
Adecuado contraste de la arteria pulmonar y sus ramas. No se observa defectos de llene sugerentes de trombos. Tronco arterial pulmonar de calibre aumentado, mide 34 mm. Corazón globalmente aumentado de tamaño, con relación VD/ VI menor de 1. Adelgazamiento y dilatación apical del VI, de aspecto secuelar isquémico, con una imagen calcificada subendocárdica, posiblemente trombo antiguo. No se observa derrame pericárdico. Aorta torácica de calibre conservado, con algunas calcificaciones parietales. Linfonodos cervicales inferiores derechos y mediastínicos prevasculares, paratraqueales superiores e inferiores derechos, subaórticos aumentados de tamaño hasta 18 mm. Derrame pleural bilateral leve, mayor a izquierda. Vía aérea principal permeable. Enfermedad pulmonar difusa caracterizada por engrosamiento septal interlobulillar, bronquiolectasias por tracción y vidrio esmerilado, de predominio periférico y basal, sin panalización a de mayor cuantía en examen previo a la que posiblemente se han agregado elementos de congestión pulmonar. Focos de relleno alveolar en el lóbulo inferior derecho. No se identifica nódulos de carácter sospechoso. Resincronizador en región pectoral izquierda, con extremos de electrodos en aurícula y ventrículo derechos y en VI a través del seno coronario. No se observa lesiones óseas destructivas. Cálculos calcificados en el lumen vesicular y cálculo de 5 mm en el lumen del colédoco.

Impresión:
Sin evidencias de tromboembolismo pulmonar. Enfermedad pulmonar difusa fibrosante con signos de edema sobreagregado. Focos de relleno alveolar del lóbulo inferior derecho. Leve derrame pleural bilateral. Cardiomegalia y cambios de aspecto secuelar isquémico apicales en VI. Dilatación de la arteria pulmonar. Adenopatías mediastínicas. Colelitiasis y coledocolitiasis.